Informe de TC de tórax
Hallazgos: Tráquea y bronquios principales permeables. Múltiples nódulos pulmonares no calcificados, el mayor de los cuales se encuentra ubicado en el lóbulo inferior izquierdo y mide 1.4 cm., los nódulos no han variado respecto al estudio previo (enero 2009) y no han aparecido nuevos nódulos. Opacidad pulmonar parenquimatosa con confluencia de estructuras broncovasculares en el segmento lateral del lóbulo medio, se asocia a retracción de la pleura adyacente y no ha variado significativamente respecto a estudio previo. La región paratraqueal superior derecha persiste una masa mediastinica que realza heterogéneamente tras la inyección de contraste y mide 2.8 cm. sin variación significativa respecto al estudio previo. El esófago torácico es de características normales.
Impresión: Control de Ca de tiroides tratado, adenopatía paratraqueal derecha estable. Múltiples nódulos pulmonares compatibles con localizaciones secundarias, sin variaciones significativas respecto a estudio previo.